Hallazgos:
Arbol traqueo-bronquial principal permeable. Nódulos sólidos polilobulados en el segmento posterior del lóbulo superior derecho, de 13 mm y en el segmento basal lateral del lóbulo inferior izquierdo, de 20 mm, los cuales presentan aumento de tamaño respecto del examen previo. No han aparecido nuevos nódulos. No se observan linfonodos mediastínicos aumentados de tamaño. Corazón de tamaño normal. Pericardio sin alteraciones. Grandes vasos mediastínicos son de trayecto y calibre normales. No se observan lesiones óseas destructivas. Reservorio de quimioterapia en pared torácica superior izquierda con extremo distal de catéter en vena cava superior.

Impresión:
Aumento de tamaño de nódulos compatibles con implantes secundarios pulmonares.